Descripción de hallazgos: Aorta torácica de calibre y trayecto conservados en todos sus segmentos. Tronco de la arteria pulmonar de 27 mm de diámetro. En la fase tardía no se observa defectos de llene en ramas principales de la arteria pulmonar. Corazón de tamaño normal. Linfonodos mediastínicos de tamaño normal. No se observa derrame pleural ni pericárdico. Árbol traqueo-bronquial principal permeable. Pulmones adecuadamente insuflados, sin imágenes de condensación ni nódulos sospechosos. Incipientes cambios degenerativos dorsales multisegmentarios. Hígado de forma y tamaño normales, con disminución de la densidad tomográfica. Vesícula parcialmente visualizada, de pared fina, sobredistendida que mide hasta 44 mm el eje transverso.
Impresión diagnóstica: Estudio angiográfico sin alteraciones. Esteatosis hepática. Sobredistensión vesicular de causa no evidente.